INFORME DE TC DE TÓRAX
DESCRIPCIÓN DE HALLAZGOS: Arbol tráqueo bronquial principal permeable. No se observan focos de condensación. Nódulo de 9 mm en el lóbulo superior izquierdo (media 6mm) y de 5 mm en segmento superior del lóbulo inferior a izquierda (media 3 mm). Se ha hecho evidente un nódulo de 6 mm en el segmento lingular superior que en examen previo era casi imperceptible (media 2 mm) y otro de 7 mm en el segmento apical del lóbulo superior derecho (media 3 mm) Superficies pleurales y pericardio sin alteraciones. Grandes vasos mediastínicos de calibre y trayecto normal. Corazón de tamaño conservado. Linfonodos mediastínicos de tamaño conservado. Esqueleto torácico sin lesiones.
IMPRESIÓN: Nódulos pulmonares compatibles con metástasis.